Descripción de hallazgos: Aorta torácica de trayecto conservado. No se observan imágenes sugerentes de hematoma, disección o úlcera aórtica. Placas de ateroma calcificadas en arco aórtico, aorta descendente y coronarias. Los diámetros aórticos son (se dispone los diámetros del estudio previo entre parentesis): · Nivel valvular: 30 (30 mm). · Nivel sinusal: 54 (54 mm). · Nivel sinotubular: 37 (38 mm). · Nivel tercio medio aorta ascendente: 43 (43 mm). · Nivel arco aórtico previo al tronco arterial BCD: 39 (39 mm). · Nivel arco aórtico entre la emergencia de la arteria carótida izquierda y subclavia izquierda: 34 (33 mm). · Nivel del istmo: 36 (36 mm). · Nivel aorta descendente proximal: 43 (42 mm). · Nivel aorta descendente en relación al bronquio fuente izquierdo: 27 (27 mm). · Nivel aorta descendente en relación a venas pulmonares inferiores: 28 (28 mm). El tronco de la arteria pulmonar es de calibre normal, mide 26 mm. No se identifican imágenes endoluminales en el árbol arterial pulmonar compatibles con trombos. Árbol traqueo bronquial principal permeable. Pulmones hipoinsuflados. No se identifican focos de condensación ni nódulos mayores a 5 mm. No se observan linfonodos mediastínicos aumentados de tamaño. Corazón de tamaño normal. Pericardio sin alteraciones.
Impresión: Dilatación aneurismática de la aorta torácica a nivel sinusal y de aorta descendente proximal, sin cambios significativos respecto al estudio previo.